Hallazgos: Tráquea y bronquios principales permeables. Bronquiectasias cilíndricas en lóbulo medio, língula y lóbulos inferiores con numerosas impactaciones mucosas. Foco de condensación-atelectasia de gran parte del lóbulo medio. Además se observan otros focos de condensación parchados de predominio peribroncovascular, acompañados de vidrio esmerilado e imagenes centrolobulillares con morfologia en “arbol en brote”. Nódulos pulmonares sólidos basales izquierdos de hasta 4 mm, sin variaciones significativas. Superficie pleural y pericárdica sin alteraciones. Corazón de tamaño normal. Persiste adenopatía hiliar derecha de hasta 11mm, ya presente en estudio previo. No se observan lesiones óseas de aspecto agresivo.
Impresión diagnóstica: Bronquiectasias con impactación mucosas en localizaciones descritas . Focos de condensación parchados bilaterales, de aspecto inflamatorio-infeccioso Nódulos pulmonares sólidos de aspecto indeterminado, sin cambios. Adenopatía hiliar derecha, inespecífica.